Tomografía computada de tórax

Hallazgos:
Arteria pulmonar y sus ramas lobares y segmentarias permeables, de calibre y trayecto conservados, sin imágenes intraluminales sugerentes de trombos. Relación VD/VI menor a 1. Aorta de trayecto y calibre normales Árbol tráqueo-bronquial principal permeable. Pulmones bien insuflados, sin sombras de condensación ni nódulos. No se observa derrame pleural. No se observa linfonodos mediastínicos aumentados de tamaño. Corazón de tamaño normal. Distensión del esófago con líquido.

Impresión diagnóstica:
No se observa lesión neoplásica.